Descripción de hallazgos: Árbol tráqueo-bronquial principal permeable. Tronco arterial braquiocefálico dilatado y de trayecto tortuoso. Es responsable del ensanchamiento mediastínico paratraqueal visible en radiografía. Escasas placas calcificadas en las paredes aorticas Extenso foco de condensación en el lobulo inferior derecho. Focos de condensación lobulillar en el segmento basal lateral del lobulo inferior izquierdo, y segmento posterior del lóbulo superior derecho. Banda atelectasica en el segmento anterior de lobulo superior izquierdo. Nódulos de 4 y 6 mm de diámetro en el lobulo medio. Nodulos de 5 y 4 mm en el lobulo superior izquierdo. Ascenso diafragmático derecho. Derrame pleural derecho laminar. No se observa linfonodos mediastínicos aumentados de tamaño. Corazón de tamaño normal.
Impresión: Extensa condensación del lobulo inferior derecho y focos lobulillar en el lobulo inferior izquierdo y superior derecho, compatibles con neumonia. Pequeños nódulos pulmonares de naturaleza indeterminada .